Descripción de hallazgos: Arbol tráqueo bronquial principal permeable. Grandes vasos mediastínicos de trayecto y calibre normal. Pulmones adecuadamente insuflados sin imágenes de condensación ni nódulos mayores a 3 mm. Persiste banda atelectásica en el segmento basal lateral del lóbulo inferior derecho sin cambios. Ha aparecido una pequeña banda lineal densa en el segmento basal antero-medial de aspecto atelectásico. No se observan linfonodos mediastínicos aumentados de tamaño. No se observa derrame pleural ni neumotórax. Corazón de tamaño normal. No se observa derrame pericárdico. Leve ascenso del hemidiafragma derecho.
Impresión: Control de Lupus, con pequeñas bandas atelectásicas, sin evidencias de infección intratorácica.